TC de tórax
Hallazgos: Se compara con examen de Diciembre del 2012. Se observa crecimiento de la gran mayoría de los nódulos identificados en control anterior, por ejemplo los mas representativos son el nódulo ubicado en el segmento apical del LSD media 3 mm y ahora 4.5 mm, el nódulo del segmento basal anterior del LID media 3 mm y ahora 5.3, otro nódulo en el segmento basal posterior del LID de 4 mm actualmente mide 7.5 mm. Árbol tráqueo-bronquial principal permeable. Grandes vasos mediastínicos de trayecto y calibre normal. Placas de ateroma calcificados en la aorta. No se observa derrame pleural. No se observa linfonodos mediastínicos aumentados de tamaño. Corazón de tamaño normal. Nódulo tiroideo izquierdo, de 31 mm. Catéter de quimioterapia normoposicionado.
Impresión: En este control se observa crecimiento de prácticamente todos los nódulos pulmonares. Nódulo tiroideo izquierdo. Ateromatosis calcica de la aorta.